Antecedentes clínicos de Ca de tiroides en control. Se dispone tomografía computada del 19 de octubre del 2017 para comparar. Hallazgos Tráquea y bronquios de calibre normal. Traqueostomía. Secreciones traqueobronquiales. Incremento significativo de tamaño de los múltiples nódulos pulmonares bilaterales, en la actualidad de hasta 30 mm en el segmento anterior del lóbulo superior derecho y segmento basal lateral del lóbulo inferior derecho (previamente de 24 y 11 mm, respectivamente). No se identifica áreas de condensación. No hay evidencias de derrame pleural. Corazón globalmente aumentado de tamaño. Calcificaciones subendocárdicas en pared inferior del tercio basal del VI, probablemente secuelas de infarto. Múltiples calcificaciones en arterias coronarias. Arteria pulmonar de calibre normal. Dilatación de la aorta ascendente hasta 47 mm. Algunas placas de ateroma calcificadas parietales aórticas. No se han agregado adenopatías mediastínicas. No se identifica lesiones óseas. Pequeña hernia hiatal por deslizamiento. Colelitiasis. Ateromatosis y dilatación del tronco celíaco. Aumento de tamaño nodular de las glándulas suprarrenales. Nódulo exofítico renal izquierdo de aspecto quístico. Calcificaciones renales izquierdas.

Impresión:
Significativo aumento de tamaño de los nódulos pulmonares bilaterales. Dilatación de aorta ascendente. Ateromatosis aortocoronaria. Cardiomegalia. Colelitiasis.